DESCRIPCIÓN DE HALLAZGOS: Tráquea y bronquios de calibre normal, permeables. Área de fibrosis focal en lóbulo inferior derecho en relación a osteofitos vertebrales. Tenues densidades centrolobulillares en lóbulos superiores. No se identifican lesiones nodulares pulmonares ni áreas de condensación. Trazas de enfisema centrolobulillar. No se identifica derrame pleural. Corazón de tamaño normal. Arteria pulmonar de calibre normal. Aorta de calibre y normal, levemente elongada, con pequeña placa ateroma calcificada las paredes. Placa ateroma hipodensa en origen de arteria subclavia izquierda que determina estenosis leve. No se identifican adenopatías en mediastino. Tiroides con moderado aumento de tamaño, con nódulos de hasta 16 mm. Se insinúa en mediastino superior No se identifican lesiones óseas. Cambios degenerativo de la columna dorsal.
IMPRESIÓN: Ateromatosis aórtica y de troncos vasculares supraaórticos. Bocio multinodular intratorácico. Trazas de enfisema centrolobulillar.